Informe de TC de tórax

Descripción de hallazgos:
Engrosamiento difuso y secreciones en la traquea y en los bronquios de los lóbulos inferiores. Severo enfisema pulmonar centrolobulillar. Se observaron nódulos en los siguientes segmentos: · Apical del lóbulo superior derecho: uno de 7 mm. con calcificación central y otro de 6 mm. no calcificado. · Antero medial del lóbulo inferior izquierdo: 6 mm. con calcificación central. Foco de condensación en la língula y aumento de atenuación del parénquima pulmonar en los segmentos posteriores del lóbulo inferior derecho, posterior del lóbulo superior derecho con condensación periférica y leve condensación subpleural en el segmento posterior del lóbulo inferior izquierdo. Pequeños nódulos morfología de árbol en brote en los lóbulos inferiores. Superficies pleurales normales. Aorta con calcificaciones parietales, de calibre normal. El tronco de la arteria pulmonar principal mide 21 mm. Corazón de tamaño normal. Linfonodos mediastínicos sin alteraciones. En el riñón izquierdo se observan quistes simples. Un nódulo cortical renal izquierdo de 22 mm. es hiperdenso espontaneamente.

Impresión diagnóstica:
· Severo enfisema pulmonar. · Nódulos pulmonares bilaterales benignos. · Nódulo en el lóbulo superior derecho no calcificado, de naturaleza indeterminada. · Foco de condensación en la língula y aumento de atenuación en el parénquima en segmento posterior de lóbulos inferiores y segmento posterior del lóbulo superior derecho, posiblemente corresponden a focos infecciosos. Se sugiere control. · Quistes renales izquierdos. · Nodulo denso cortical renal izquierdo que posiblemente corresponde a un quiste con contenido proteinaceo. Se sugiere considerar evaluar con Ecotomografía.